Informe de TC de tórax

Descripción de hallazgos:
Tráquea y árbol bronquial principal permeable. Discreto engrosamiento de las paredes bronquiales a nivel subsegmentario. Se mantiene de similares características el enfisema centrolobulillar y paraseptal de predominio en lóbulos superiores, y los pequeños quistes pulmonares antes descritos. Se mantienen sin cambios las opacidades difusas en vidrio esmerilado de predominio en lóbulos inferiores y lóbulo medio. Nódulo sólido de 5 mm en el lóbulo medio (imagen 198), de aspecto indeterminado. Otros más pequeños calcificados, de aspecto benigno en ambos lóbulos inferiores (imagen 187 y 211). Se mantienen las finas bandas atelectásicas del lóbulo medio y língula. No se observan focos de condensación No se observa derrame pleural ni neumotórax. Corazón de tamaño normal, calcificaciones coronarias. No se observa derrame pericárdico. Grandes vasos mediastínicos de calibre y trayecto conservado. El tronco de la arteria pulmonar mide de 25 mm. Ateromatosis calcificada del arco aórtico y aorta descendente. Adenopatías mediastínicas, la mayor a nivel subcarinal, con calcificaciones, mide 20 mm de diámetro en su eje corto, otras prominentes a nivel paratraqueal inferior derecho e hiliares izquierdas, similares a estudio previo. Bocio multinodular. Ha disminuido de tamaño de lesión focal hepática, descrita previamente. Las alteraciones renales derechas se mantienen.

Impresión diagnóstica:
Enfermedad pulmonar difusa compatible con neumonía descamativa (DIP), asociado a enfisema, concordantes con hábito tabáquico. Nódulo pulmonar de aspecto indeterminado en el lóbulo medio que no estaba presente en estudio anterior. Adenopatías mediastínicas e hiliares, sin cambios. Ateromatosis aórtica. Bocio nodular.